TC de tórax
Hallazgos: Árbol traqueo-bronquial principal permeable. Pulmones adecuadamente insuflados, sin imágenes de condensación ni nódulos. Leve neumotórax en superficie apical derecha. Bulas subpleurales apicales bilaterales, de mayor cuantía a izquierda donde se observa bula predominante de 13 mm. Suturas metálicas en el lobulo superior izquierdo. No se observa derrame pleural. Grandes vasos mediastínicos sin alteraciones. Linfonodos mediastínicos de tamaño normal. Corazón de tamaño normal Tubo pleural con extremo distal situado a nivel de lóbulo superior derecho asociado a leve cantidad de enfisema subcutáneo de la pared costal derecha.
Impresión diagnóstica: Leve neumotórax apical derecho. Bulas subpleurales apicales bilaterales.